TOMOGRAFÍA COMPUTADA DE TÓRAX

HALLAZGOS:
Artefacto de movimiento respiratorio. Vía aérea principal permeable. Engrosamiento septal liso de predominio basal y tenues opacidades en vidrio esmerilado en base pulmonar izquierda. Moderado derrame pleural bilateral, con densidad de agua y sin signos de loculación. Atelectasias pasivas segmentarias y subsegmentarias de los lóbulos inferiores, mayor a izquierda. No se observan focos categóricos condensación ni nódulos pulmonares sospechosos. Corazón aumentado de tamaño, con crecimiento del VI. No se observa derrame pericárdico significativo. Calcificaciones de las arterias coronarias y del plano valvular aórtico. Grandes vasos mediastínicos de calibre normal. Calcificaciones parietales de la aorta y de algunos troncos supraaórticos. No se observan linfonodos estribos aumentados de tamaño. Fracturas de cuerpo costales anteriores izquierdos de aspecto reciente. Acuñamiento anterior del cuerpo vertebral de L2, antigua. Tiroides aumentada de tamaño, a expensas del lóbulo tiroideo derecho que se insinúa hacia el mediastino, con algunos nódulos hipodensos.

IMPRESIÓN:
Signos de congestión pulmonar. Cardiomegalia con crecimiento ventricular izquierdo. Moderado derrame pleural bilateral con atelectasias en ambos lóbulos inferiores. Ateromatosis aortocoronaria y de vasos supraaórticos. Fracturas de aspecto reciente de arcos costales anteriores izquierdos. Bocio nodular.